Tomografía computada de tórax
Hallazgos: Tráquea y bronquios principales permeables. Pulmones de volumen y arquitectura normal, en lóbulo inferior izquierdo persiste un nódulo de 4 mm, sin cambios. Los demás nódulos subpleurales descritos en lóbulos inferiores tampoco han experimentado variaciones. No observo signos de linfangitis ni lesiones pulmonares nuevas. En este estudio no contrastado no se demostró adenopatías en mediastino, corazón y los grandes vasos son de calibre y trayecto normal, superficies pleurales normales, sin derrame pleural. Pericardio fino, sin derrame. Respecto a la estructura ósea está no muestra lesiones destructivas a consignar.
Impresión: Nódulos pulmonares indeterminados, que permanecen estables al comparar con estudio previo.